INFORME DE TC DE TÓRAX

HALLAZGOS:
Árbol traqueo bronquial principal permeable. Áreas de enfisema paraseptal de predominio apical. Enfermedad pulmonar intersticial difusa, caracterizada por área de retículo intra e interlobulillar de predominio periférico, sin un claro gradiente apico basal, asociado a bronquiectasias por tracción, y a discretas áreas en vidrio esmerilado, de predominio basal. Múltiples nódulos pulmonares sólidos, bilaterales, el mayor de ellos se ubica en el segmento basal, lateral del lóbulo inferior derecho, mide 11 mm (imagen 119). Corazón de tamaño normal, con adecuada relación ventrículo derecho-ventrículo izquierdo. No se observa derrame pericárdico. Grandes vasos mediastínicos de calibre y trayecto habitual. La aorta ascendente mide 29 mm y el tronco de la arteria pulmonar mide 27 mm. Se observan adenopatías mediastínicas a nivel paratraqueal superior derecho, subaórticos e hiliares. La mayor de ellas mide 14 mm. Pequeña hernia hiatal. Esqueleto óseo torácico sin lesiones.

IMPRESIÓN:
Numerosos nódulos pulmonares sólidos bilaterales de naturaleza indeterminada. ¿ Implantes secundarios? Enfisema asociado a enfermedad pulmonar intersticial difusa con elementos de fibrosis. Adenopatías mediastínicas e hiliares.